Informe de TC de tórax
Hallazgos: Se logra adecuado contraste en aorta, la cual en todas sus porciones torácicas es de calibre normal. No se demuestran defectos de llene ni salientes de perfil. Se logra adecuado contraste a nivel de arteria pulmonar y ramas segmentarias.No se observan defectos de llene sugerentes de trombos. Arteria pulmonar a nivel de la bifurcación de calibre normal. Cámaras cardiacas de tamaño normal, sin desviación de septo y con relación VD/VI menor a 1. Árbol tráqueo-bronquial principal permeable. Grandes vasos mediastínicos de trayecto y calibre normal. Pulmones bien insuflados, sin imágenes de condensación.Pequeños nódulos pulmonares bilaterales, el mayor de 8mm se localiza en el aspecto lateral del segmento medial del lóbulo medio. No se observa derrame pleural. No se observa linfonodos mediastínicos aumentados de tamaño. Imagen de aspecto quístico en riñón derecho, de 3cm. Pequeño cálculo de 3mm en el riñón izquierdo.
Impresión: Pequeños nódulos pulmonares inespecíficos. Quiste renal derecho.Nefrolitiasis izquierda.